Informe de TC de tórax
Hallazgos: Árbol traqueo bronquial principal permeable, escasas secreciones traqueales. Bronquiectasias y bronquiolectasias cilíndricas en ambos pulmones. La extensión del compromiso pulmonar no ha variado significativamente respecto a examen previo, sin embargo, ahora no se observa condensaciones, la afectación corresponde a engrosamiento de los septos interlobulillares y a áreas parcheadas de vidrio esmerilado, con algunas bandas parenquimatosas periféricas. Pequeño nódulo sólido de 3 mm en el segmento basal lateral del lóbulo inferior izquierdo (258). Superficies pleurales y pericardio sin alteraciones. Corazón de tamaño normal. Aorta ascendente dilatada, mide 41 mm mm, tronco pulmonar de 33 mm. Resto grandes vasos de trayecto y calibre normales. Calcificaciones en arteria coronaria izquierda y ramas abdominales de la aorta. No se observan linfonodos mediastínicos aumentados de tamaño. Nódulo hipodenso en lóbulo derecho tiroideo de 14 mm y otro nódulo calcificado de 10 mm. En lóbulo izquierdo otro nódulo de 11 mm. Espondilosis y osteocondrosis de la columna multisegmentaria, no se observan lesiones óseas de aspecto agresivo.
Impresión: Resolución parcial del compromiso pulmonar bilateral, según lo descrito. Aorta ascendente y tronco de la arteria pulmonar dilatados. Calcificaciones aorto-coronarias. Nódulos tiroideos.